TOMOGRAFÍA COMPUTADA DE TÓRAX
DESCRIPCIÓN DE HALLAZGOS: Árbol raqueo-bronquial principal permeable. Persisten las opacidades en vidrio esmerilado de predominio en los lóbulos superiores y los cambios fibróticos pulmonares perbroncovasculares de base de predominio inferior, ya conocidos. También persisten los quistes pulmonares bilaterales. Se han agregado imágenes de relleno alveolar peribroncovascular y foco de condensación en el segmento superior del LID, al comparar con examen previo. Elementos de sutura en la língula. No se aprecia derrame pleural ni pericárdico. Ya no se observa el neumotórax izquierdo. Neumotórax loculado anterior derecho sin cambios. Corazón de tamaño normal. No se observan variaciones significativas en el diámetro aórtico ni tampoco aumento de densidad espontánea de las paredes aórticas ni de los vasos supraaórticos. El tronco de la arteria pulmonar mide 29 mm. Adenopatía paratraqueal superior derecha de 10 mm. No se observan otros linfonodos mediastínicos mayores de 10 mm. Fracturas antiguas de los 5ª y 6° arcos costales anteriores derechos, con puente óseo y algunas calcificaciones adyacentes, sin cambios. El aumento de densidad de las partes blandas de la región cervical inferior derecha, en relación a sitio de inserción de un antiguo catéter de ECMO, se observa de menor tamaño. Catéter venoso epicutáneo derecho, con extremo distal en vena cava superior.
IMPRESIÓN DIAGNÓSTICA: Enfermedad pulmonar intersticial fibrótica. Respecto al estudio previo disponible han aparecido imágenes de relleno alveolar y condensación en el segmento superior del lóbulo inferior derecho, hallazgos que pueden traducir un proceso infeccioso sobreagregado. Disminución de tamaño del hematoma cervical inferior derecho. Resto del examen sin variaciones significativas.